TC de tórax

Hallazgos:
Árbol traqueo bronquial principal permeable. Tubo traqueal con extremo distal a 20 mm de la carina. Atelectasia de los lóbulos inferiores, ausentes en estudio previo. No se observan imágenes de condensación ni nódulos mayores a 3 mm. Leve derrame pleural bilateral, con derrame intracisural derecho, ausente en estudio previo. Pericardio sin alteraciones. Corazón de tamaño conservado. Tronco de la arteria pulmonar de 26 mm de diámetro. No se observa linfonodos mediastínicos mayores a 10 mm. Aorta con placas de ateroma parcialmente calcificadas, de calibre conservado. Vasos supraaórticos de trayecto y calibre conservados, permeables, también con placas de ateroma Catéter yugular derecho, con extremo distal en vena cava superior. Sonda enteral con extremo distal en el cuerpo del estómago. No se observa lesiones óseas traumáticas ni destructivas.

Impresión:
Atelectasia de lóbulos inferiores. Leve derrame pleural bilateral. Ateromatosis aórtica.